Tomografía computada de tórax
Descripción de hallazgos: Arbol traqueo-bronquial principal permeable. Conglomerado de adenopatías supraclaviculares derechas de aproximadamente 3,4 x 2,4 cm y otro adyacente de 2,3 x 2 cm aproximadamente. Nódulo sólido periferico de 10 mm ubicado en segmento anterior del lóbulo superior derecho; nódulo sólido de 7 mm en el segmento apical del lóbulo superior derecho. Nódulo sólido en segmento ápico-posterior del lóbulo superior izquierdo de 10 mm. Nódulo en vidrio esmerilado de 6 mm en segmento superior del lóbulo inferior izquierdo. Densidades lineales y engrosamiento pleuroparenquimatoso en el segmento apicoposterior del lóbulo superior izquierdo, compatible con secuelas de neumonitis actínica. A nivel del segmento superior del lóbulo inferior del lado derecho se observa bula de 13 mm. Superficies pleurales y pericárdicas sin alteraciones. Silueta cardíaca de tamaño normal. Grandes vasos mediastínicos son de trayecto y calibre normal. Aorta ascendente mide 24 mm, descendente 20 y tronco de la arteria pulmonar 25 mm. Linfonodo subcarinal de 13 mm. Esqueleto óseo sin alteraciones
Impresión: Nódulos pulmonares sólidos y en vidrio esmerilado de naturaleza indeterminada. Adenopatias supraclaviculares derechas y subcarinales. Secuelas de neumonitis actinica en el lobulo superior izquierdo.